Informe de TC de tórax
Descripción de hallazgos: Árbol traqueo-bronquial principal permeable, con extremo distal de tubo traqueal a 23 mm de la carina. Persisten los 2 tubos de drenaje pleural derechos con extremos distales ubicados en el aspecto posterior y apical del lóbulo superior derechos. Disminución del enfisema de las partes blandas torácicas derechas. Resolución del neumotórax derecho. No han aparecido focos de condensación ni derrame pleural. Persisten los cambios de aspecto cicatricial en el segmento apical del lóbulo superior derecho. Corazón de tamaño normal. No se observa derrame pericárdico. Catéter venoso central yugular izquierdo con extremo distal en vena cava superior. Ateromatosis aórtica, de vasos supraaórticos y coronaria. Proceso inflamatorio cérvico-torácico con colección periesofágica ubicada en el mediastino visceral, con mejor definición de su pared, multiloculada y con mayor contenido aéreo en su interior. Presenta similar extensión, desde la región cervical extendiéndose hacia caudal hasta nivel de las venas pulmonares superiores (infracarinal), de similar tamaño y espesor en comparación a estudio previo. Sonda enteral con el extremo distal en la primera porción del duodeno. No se observan linfonodos mediastínicos mayores de 10 mm. Resto sin cambios.
Impresión: Control de mediastinitis descendente con colección multiloculada mejor delimitada y mayor contenido aéreo, manteniendo similar extensión craneocaudal y tamaño. Resolución del neumotórax derecho. Menor enfisema de las partes blandas de la pared torácica derecha. Resto sin cambios significativos que consignar.